INFORME DE TC DE TÓRAX
HALLAZGOS: Se compara del 24 de Julio. Ha disminuido la condensación del lóbulo inferior derecho al comparar con estudio previo. Las imágenes de abscedación también han disminuido de tamaño. El derrame pleural permanece sin variaciones significativas, persistiendo el moderado engrosamiento pleural y cambios inflamatorios del tejido adiposo extrapleural adyacente. Linfonodos hiliares derechos aumentados de tamaño. En el hemotórax izquierdo persisten las opacidades nodulares visualizadas en estudios previos, una de ellas que correspondía a una condensación nodular cavitada del segmento superior del lóbulo inferior. Corazón y grandes vasos sin cambios. No se observan signos de trombo embolismo pulmonar.
IMPRESIÓN: Disminución de la condensación en el lóbulo inferior derecho. Derrame pleural derecho con signos inflamatorios de la pleura sin variaciones. Focos infecciosos izquierdos sin cambios.